HALLAZGOS:
Árbol traqueo-bronquial principal permeable. Escasas secreciones en tráquea. No se observa imágenes de condensación. Pequeña opacidad nodular en vidrio esmerilado de 3 mm en segmento basal posterior del lóbulo inferior derecho (imagen 226), sin cambios y que pudiera corresponder a una estructura broncovascular. El nódulo calcificado benigno de 21 mm del segmento anteromedial del lóbulo inferior izquierdo tampoco muestra variaciones. Banda atelectásica en la língula. Superficies pleurales y pericardio sin alteraciones. Corazón de tamaño normal. Grandes vasos mediastínicos de trayecto y calibre normales. No se observa linfonodos mediastínicos aumentados de tamaño. Algunos linfonodos calcificados subcarinales e hiliares. Esqueleto torácico sin lesiones traumáticas ni infiltrativas evidentes. Reservorio de quimioterapia en región pectoral derecha, con extremo distal del catéter en vena cava superior.

IMPRESIÓN:
Examen sin hallazgos de diseminación torácica. Nódulo calcificado basal izquierdo benigno.